INFORME DE TC DE TÓRAX
DESCRIPCIÓN DE HALLAZGOS: Árbol tráqueo-bronquial principal permeable. Tubo endotraqueal con lumen distal en la carina. Pulmones poco insuflados, atelectasias pasivas bibasales. Foco de condensación en el segmento posterior del LSD. Leve derrame pleural, no se aprecia neumotórax. No se observa linfonodos mediastínicos aumentados de tamaño. Corazón de tamaño normal. Grandes vasos mediastínicos de trayecto y calibre normal. Superficie pericárdica sin alteraciones. Elementos de fijación de la columna con tornillos transpediculares bilaterales en T8-T7 y T3-T4. Barra vertebral T5-T6. Signos de espondilodiscitis descritos en estudio de abdomen.
IMPRESIÓN DIAGNÓSTICA: Foco de condensación en el segmento posterior del LDS. Atelectasias bibasales. Barras de estabilización de la columna dorsal. Vértebra en bloque.